TC de tórax
Hallazgos: Traquea y bronquios principales permeables, de calibre conservado. En comparación a examen previo persisten multiples focos parcheados de relleno alveolar y con densidad en vidrio esmerilado, de distribución al azar con zonas focales bi basales de patrón reticular que sugiere organización. Impresiona un aumento de los focos en vidrio esmerilado en ápice pulmonar derecho, resto de los focos sin grande svariaciones. Se observa mayor derrame pleural bilateral, más significativo a derecha. Aorta discretamente dilatada en forma difusa, con placas ateromatosas calcificadas en vasos supra aorticos, arco aortico y arterias coronarias. Se esboza en cortes abdominales prótesis aórtica infra renal. Adenopatías mediastinicas pretraqueales, para esofágicas y en ventana aorto pulmonar de hasta 11 mm. de diámetro menor, sin cambios. Corazón de tamaño normal. Pericardio sin alteraciones. Esqueleto torácico sin lesiones.
Impresión: Persistencia de múltiples focos parcheados de relleno alveolar y con densidad en vidrio esmerilado, algo mas significativos en ápice derecho, de leve mayor cuantia. Puede estar en contexto de enfermedad pulmonar difusa, correlacionar con antecvedentes.. Aumento del derrame pleural bilateral, mayor a derecha. Adenopatías mediastínicas, sin cambios.